Informe de TC de tórax

Hallazgos:
Árbol traqueo-bronquial principal permeable. Tubo endotraqueal ubicado a 25 mm de la carina. Focos de condensación atelectásicos bibasales, asociada a otros foco de condensación del segmento lateral del lóbulo medio e inferior de la língula. Leve a moderado derrame pleural bilateral, de franco predominio derecho, sin evidencia de loculación. No hay derrame pericárdico. Corazón de tamaño normal. Grandes vasos mediastínicos de trayecto y calibre normales. Linfododos mediastínicos de grosor conservado, el mayor, paratraqueal derecho mide 8 mm. Esqueleto torácico sin lesiones traumáticas ni infiltrativas evidentes. Sonda enteral con extremo infradifragmático.

Impresión diagnóstica:
Focos de condensación atelectásicos bibasales y en língula y lobulo medio. Leve a moderado derrame pleural bilateral, de predominio a derecha, sin signos de loculación.